Hallazgos: Vía aérea principal permeable. Ha disminuido de tamaño del foco de condensación central peribroncovascular del lóbulo medio y se ha resuelto el foco del lóbulo inferior derecho. No se observa nódulos de carácter sospechoso. Discreto engrosamiento del intersticio axial y periférico bilateral. Leve derrame pleural bilateral mayor a derecha. Grandes vasos mediastínicos permeables y de calibre normal. Corazón de tamaño normal. No se observa derrame pericárdico. Glándula tiroides heterogénea. Reservorio de quimioterapia en hemitórax izquierdo, con extremo distal de catéter insinuado en aurícula derecha. Catéter yugular derecho con extremo distal en aurícula derecha. No se observa adenopatías. Signos de edema del tejido adiposo subcutáneo del brazo derecho proximal. No se observa lesiones óseas destructivas.
Impresión: Disminución de tamaño del foco de condensación del lóbulo medio y resolución del foco del lóbulo inferior izquierdo. Leve derrame pleural bilateral. Algunos signos de edema pulmonar.